Hallazgos:
Árbol traqueobronquial principal permeable. Tubo endotraqueal a 29 mm de la carina. El derrame pleural bilateral moderado impresiona de leve mayor cuantía que en examen previo, persistiendo de bordes convexos a derecha, sugerentes de loculación. Ambos presentan densidad líquida, no se observan engrosamientos pleurales. Atelectasia y condensación casi completa del lóbulo inferior izquierdo. Atelectasia y condensación de los segmentos basales del lóbulo inferior derecho. El foco de condensación del segmento posterior lóbulo superior derecho se observa de leve menor tamaño. Leve aumento de tamaño del foco de condensación del segmento apicoposterior del lóbulo superior izquierdo. Opacidades en vidrio esmerilado en lóbulos superiores, de mayor extensión que en examen previo. Corazón de tamaño conservado. Grandes vasos mediatínicos de calibre y trayectos conservados. Ateromatosis cálcica aórtica y de vasos supraaórticos. Cateter venoso central yugular derecho con extremo distal en la unión cavo-atrial y subclavio izquierdo en vena cava superior. Sonda enteral con extremo distal infradiafragmático. No se observan linfonodos mediatínicos aumentados de tamaño. Tiroides heterogénea. Disminución de altura de los cuerpos vertebrales dorsales inferiores.

Impresión:
Derrame pleural bilateral de mayor cuantía que en examen previo, con signos de loculación a derecha. Focos de condensación y atelectasia bilaterales de mayor tamaño que en examen previo. Resto sin cambios.